Tomografía computada de tórax

Hallazgos:
Árbol traqueobronquial principal permeable. No se identifican focos de condensación ni nódulos sospechosos. Fina banda atelectásica en el LII. No se observa derrame pleural ni neumotórax. Corazón de tamaño normal. No se observa derrame pericárdico. Grandes vasos mediastínicos de calibre normal. Mínima ateromatosis cálcica del arco aórtico. La adenopatía paracardíaca derecha en control ha disminuido de tamaño, actualmente mide 5 mm (previamente 7 mm). No han aparecido adenopatías mediastínicas. Las adenopatías axilares derechas han disminuido progresivamente de tamaño. Ha disminuido de tamaño el nódulo mamario derecho, el izquierdo se mantiene sin cambios. No se observan lesiones óseas de aspecto agresivo. Reservorio de quimioterapia en región pectoral derecha con extremo distal de catéter en vena cava superior. Hernia hiatal.

Impresión:
Disminución de tamaño de la adenpatía paracardíaca derecha y del nódulo mamario derecho. Disminución de tamaño de las adenopatías axilares . Ateromatosis aórtica.